Informe de TC de tórax

Hallazgos:
Se compararon los nódulos ubicados en los siguientes segmentos: SEGMENTO 03/11/2011 (mm) 30/08/2011 23/05/2011 Apico-posterior del LSI 8 8 5 Língula 14 13 10 Posterior del LII 14 13 11 Posterior del LID 10 7 9 Superior del LID 18 17 15 No han aparecido otros nódulos No se observan focos de consolidación pulmonar. Superficies pleurales normales. Corazón de tamaño normal. La aorta ascendente mide 34 mm y la aorta descendente 24 mm. La arteria pulmonar principal mide 24 mm. Placas de ateroma calcificadas en la aorta. Linfonodos mediastínicos de tamaño normal. Foco de esclerosis en el cuerpo vertebral de T6, sin cambios al comparar con estudio anterior.

Impresión:
Aumento de tamaño de nódulos pulmonares.